Informe de TC de tórax
Hallazgos: Examen técnicamente adecuado, con buena opacificación de la arteria pulmonar y sus ramas. Defectos de llene excéntricos, que forman ángulos obtusos con la pared en la arteria pulmonar derecha y en las ramas para los segmentos basal lateral del lóbulo inferior derecho, segmento medial del lóbulo medio y anterior del lóbulo superior derecho. Mismos hallazgos se observan en las ramas para el segmento anterior del lóbulo superior izquierdo, lingular, pequeño defecto lineal en el tronco común de las ramas para el lóbulo inferior izquierdo y segmento basal antero medial. Tronco de la arteria pulmonar de 32.5 mm de diámetro. Reflujo del medio de contraste hacia venas suprahepáticas. Cámaras cardiacas de tamaño conservado, con relación VD/VI < 1. Grandes vasos mediastínicos sin alteraciones. Tenue ateromatosis cálcica de aórtica de troncos supraaórticos. No se observan linfonodos mediastínicos aumentados de tamaño. Superficies pleurales y pericardio sin alteraciones. Árbol traqueo-bronquial principal permeable. No se observa imágenes de condensación. Nódulo de 6 mm subpleural ovalado en el segmento lateral del lóbulo medio (imagen 145). Retículo subpleural en el aspecto posterior de ambos hemicampos pulmonares, de predominio basal, inespecífico. Pequeña hernia hiatal. Esqueleto torácico sin lesiones destructivas.
Impresión diagnóstica: Tromboembolismo pulmonar de aspecto crónico de arteria pulmonar derecha y segmentarios bilaterales, asociado a signos de hipertensión pulmonar secundaria. Retículo subpleural de predominio basal, inespecífico. Pequeño nódulo pulmonar en lóbulo medio, inespecífico. Pequeña hernia hiatal.